Antecedentes: Prótesis de aorta ascendente, descartar síndrome aórtico agudo. Se compara con Angiotc de 2016.
Hallazgos: Prótesis de aorta ascendente y endoprótesis metálica de aorta descendente, sin cambios respecto a estudio previo, sin signos de complicación. No se observa hematoma intramural ni nuevos flap de disección en la aorta torácica, tampoco cambios inflamatorios perivasculares. Orígenes de los troncos supraaórticos permeables y de calibre normal. Raíz aórtica de calibre normal. El origen de las arterias coronarias es normal y está permeable. Trombosis crónica periprotésica en aorta descendente sin cambios, diámetro máximo de la aorta descendente torácica de 57 mm, sin cambios, medido a la altura de la desembocadura del seno coronario. Placas de ateroma calcificadas parietales aórticas y en los troncos supraaórticos. Tronco arterial pulmonar de calibre normal. Corazón con aumento de grosor de las paredes de VI. No se observa derrame pericárdico. Calcificaciones coronarias. Linfonodos mediastínicos normales. No se observa derrame pleural. Vía aérea principal permeable. No se observan focos de condensación ni nódulos pulmonares de carácter sospechoso. Alambres de esternotomía continuos y clips quirúrgicos en el mediastino anterior. Finos electrodos epicárdicos. Se ha definido una lesión osteolítica, con importante componente de partes blandas de contorno lobulado en el séptimo arco costal anterior izquierdo, a nivel de la unión costocondral, mide aproximadamente 41 x 46 mm, que se extiende al tejido adiposo paracardíaco derecho. Otras imágenes hipodensas en tercer y quinto arco costales posteriores izquierdos, inespecíficas.
Impresión: Sin evidencias de síndrome aórtico agudo. Prótesis de aorta ascendente y endoprótesis de aorta ascendente sin signos de complicación y sin cambios. Lesión focal ósea de aspecto agresivo costal izquierda. Hipertrofia ventricular izquierda. Ateromatosis aortocoronaria.